Descripción de hallazgos:
Arbol tráqueo bronquial principal permeables. Pulmones adecuadamente insuflados, sin imágenes de condensación. En el segmento anterior del lóbulo superior derecho se observan dos pequeños nódulos calcificados de hasta 3 mm. de aspecto benigno Superficies pleurales sin alteraciones. En el mediastino anterior se observa una masa homogénea, sin calcificaciones, de 29 mm., que contacta con el pericardio, sin evidencias categóricas de infiltración de éste, Corazón de tamaño normal. Grandes vasos mediastínico de trayecto y calibre normales. Aorta con calcificaciones en su pared. No se observan linfonodos mediastínicos aumentados de tamaño. Espondilosis dorsal. Nódulo tiroídeo izquierdo de 27mm.

Impresión diagnóstica:
Masa mediastínica anterior compatible con timoma. Nódulo tiroídeo. Ateromatosis aórtica.